Hallazgos:
Vía aérea principal permeable. Enfisema paraseptal leve y centroacinar leve, con bulas de hasta 24 mm. Artefacto de movimiento que limita la evaluación parenquimatosa, en este contexto se identifican algunos nódulos pulmonares bilaterales sólidos, en mayor número a derecha. Los de mayor tamaño ubicados en los segmentos apical y anterior del LSD, miden de 8 mm (imágenes 90 y 131, respectivamente). Pequeños nódulos mixtos en lóbulo superior derecho (imágenes 66 y 74). Atelectasia parcial de la língula y de los segmentos basales de los lóbulos inferiores, asociado al leve dilatación bronquial. No se observa panalización. No se identifican focos de condensación. Mínima derrame pleural derecho. Corazón de tamaño normal. No se observa derrame pericárdico. Grandes vasos mediastínicos de calibre conservado. Trombo que ocluye de forma parcial el lumen de la vena cava inferior. El tronco de la arteria pulmonar mide 25 mm. Ateromatosis aórtica y de vasos supraaórticos. Adenopatías prevasculares, en ambas cadenas mamarias internas, paracardíacas bilaterales y retrocrurales de hasta 24 mm. Linfonodo aortopulmonar calcificado. No se observan lesiones óseas de aspecto infiltrativo. Fractura antigua del tercio medio de la clavícula izquierda. Ascenso de la cúpula frénica izquierda. Catéter yugular derecho con extremo distal en aurícula derecha. Sonda enteral con extremo distal infradiafragmático.

Impresión diagnóstica:
Nódulos pulmonares bilaterales de naturaleza indeterminada, dado antecedentes pudieran corresponder a implantes secundarios. Adenopatías mediastínicas, paracardíacas bilaterales, retrocrurales y mamarias internas. Enfisema pulmonar leve. Leve derrame pleural derecho. Trombosis parcial de la vena cava inferior. Ateromatosis aórtica y de vasos supraaórticos.